INFORME DE TC DE TÓRAX
DESCRIPCIÓN DE HALLAZGOS: Examen técnicamente adecuado, con buena opacificación del tronco arteria pulmonar y sus ramas. No se observan defectos de llene en el árbol arterial pulmonar que sugieran trombos. Corazón aumentado de tamaño, a expensas de ambas aurículas. Relación VD/VI < 1. No se observa derrame pericárdico. Calcificaciones del anillo aórtico, plano valvular mitral y arterias coronarias. Tronco de la arteria pulmonar dilatado, mide 37 mm. El resto de los grandes vasos mediastínicos de trayecto calibre normal. Placas de ateroma calcificada en arco aórtico, aorta descendente y troncos supraaórticos. Moderado derrame pleural bilateral, con componente cisural, mayor a izquierda. No observo adenopatías mediastínicas ni hiliares. En el parénquima pulmonar evaluables se identifican engrosamiento septal liso y opacidades en vidrio esmerilado, como signos de congestión pulmonar.
IMPRESIÓN: Examen sin evidencia tromboembolismo pulmonar. Dilatación biauricular y del tronco arterial pulmonar, que puede reflejar hipertensión pulmonar. Signos de edema pulmonar agudo asociado a moderado derrame pleural bilateral. Ateromatosis coronaria. Calcificaciones en anillo aórtico y del plano valvular mitral.